INFORME DE TC DE TÓRAX
DESCRIPCIÓN DE HALLAZGOS: Árbol tráqueo-bronquial principal permeable. Grandes vasos mediastínicos de trayecto y calibre normal. Pulmones bien insuflados, sin imágenes de condensación. Nódulo sólido de 23 x 20 x 20 mm con bordes espiculados en segmento anterior del lóbulo superior izquierdo. Numerosos nódulos y micronódulos de distribución aleatoria, destacando un nódulo de 8 mm en segmento basal medial del LID y un nódulo en vidrio esmerilado de 14 mm en segmento basal anterior del LID. No se observa derrame pleural. Adenopatías paratraqueales inferiores bilaterales, subcarinales, aortopulmonares e hiliares bilaterales de hasta 25 mm. Múltiples lesiones óseas, mixtas, de predomino esclerótico, comprometiendo húmero derecho, costillas derechas (primera, cuarta y octava) y cuerpos vertebrales dorsales. Defectos de lineales no oclusivos en rama interlobar derecham y ramas segmentarias basales derechas compatibles con trombos. Cmaras cardiacas de tamaño normal. Relación VD/Vi menor a 1.
IMPRESIÓN: Nódulo pulmonar izquierdo de aspecto neoplásico, con nódulos y micronódulos bilaterales, compatibles con implantes secundarios. Adenopatías mediastínica e hiliares. Múltiples lesiones óseas de aspecto metastásico. Tromboembolismo pulmonar sin evidencias de sobrecarga del VD.